Hallazgos: Árbol traqueo-bronquial principal permeable. Pulmones bien insuflados, sin imágenes de condensación ni nódulos. Minimo enfisema. Superficies pleurales y pericardio sin alteraciones. Corazón de tamaño normal. Grandes vasos mediastínicos de trayecto y calibre normales. Se observan algunas placas de ateroma calcificado en arco aórtico. No se observan linfonodos mediastínicos aumentados de tamaño. Esqueleto torácico sin lesiones. Pequeña hernia diafragmática posterior izquierda, sin signos de complicaciones. Pequeños quistes simples hepáticos.
Impresión diagnóstica: Pequeña hernia diafragmática posterior izquierda no complicada. Ateromatosis cálcica aórtica. Mínimo enfisema.